TC de tórax
Hallazgos: Árbol tráqueo bronquial principal permeable. Enfisema centrolobulillar y bulas bilaterales. Persisten los nódulos pulmonares bilaterales de similares características y tamaño con respecto al examen previo. Opacidad en banda en el ápice izquierdo de aspecto cicatricial. No observo imágenes de condensación ni derrame pleural. Grandes vasos mediastínicos de trayecto y calibre conservado. No se observa linfonodos mediastínicos aumentados de tamaño. Corazón de tamaño conservado. Nódulo tiroideo derecho de similares características con respecto al examen previo.
Impresión diagnóstica: Nódulos pulmonares sin cambios al comparar con examen previo. Enfisema pulmonar. Cambios ciatriciales en el LSI.